Informe de TC de tórax

Antecedentes:
Apnea del sueño.

Hallazgos:
Tráquea y bronquios permeables, de calibre normal. Parénquima pulmonar sin focos de condensación ni nódulos sospechosos. Pequeña imagen quística basal derecha de aspecto enfisematoso. Superficies pleurales normales, sin derrame. Aorta torácica de trayecto y calibre conservado. Leve aumento de calibre del tronco de la arteria pulmonar, mide 31 mm. Corazón de tamaño normal. No se observan linfonodos mediastínicos o hiliares aumentados de tamaño. No se identifican lesiones óseas. Cicatrices renales izquierdas.

Impresión:
Leve aumento de calibre del tronco arterial pulmonar.